Tomografía computada de tórax
Hallazgos: Árbol tráqueo-bronquial principal permeable. Secreciones a nivel de la carina. Regresión casi completa de las opacidades del lóbulo superior izquierdo, persistiendo un pequeño foco de relleno alveolar peribroncovascular en el segmento anterior y bandas parenquimatosas asociadas a disminución de volumen. Atelectasia subsegmentaria basal izquierda. No han aparecido nuevas opacidades pulmonares. No se observa derrame pleural. Corazón de tamaño normal. Calcificaciones en arterias coronarias y en válvula aórtica. Grandes vasos mediastínicos de trayecto y calibre normales. Placas de ateroma con calcificaciones en aorta y vasos arteriales supraaórticos. No se observa linfonodos mediastínicos aumentados de tamaño.
Impresión: Regresión significativa de las opacidades del lóbulo superior izquierdo, según lo descrito. Ateromatosis cálcica de aorta, arterias coronarias y troncos supraaórticos.